Informe de TC de tórax
Hallazgos: Arbol tráqueo bronquial principal permeable. Pulmones moderadamente insuflados, con enfisema centro lobulillar y paraseptal heterogéneo de predominio en lóbulos superiores. Nódulo triangular subpleural de 6 mm. (imagen 112) en el LII, que no ha variado. Nódulo ovalado de 4 mm. en el lóbulo superior izquierdo (imagen 61). Finas bandas atelectásicas en ambas bases pulmonares, las que se resuelven en adquisición en posición prono. Superficies pleurales normales. Corazón y grandes vasos de calibre y trayecto normales, no hay alteraciones pericárdicas. No se observa adenopatías mediastínicas.
Impresión: Nódulos pulmonares de aspecto indeterminado, se sugiere control idealmente con tomografía computada en seis meses.